Informe de TC de tórax
Descripción de hallazgos: Árbol tráqueo-bronquial principal permeable. Bandas atelectásicas subsegmentarias basales bilaterales mayores a derecha. Ascenso diafragmático derecho. Grandes vasos mediastínicos de trayecto y calibre normal. Pulmones bien insuflados, sin sombras de condensación ni nódulos. No se observa derrame pleural. No se observa linfonodos mediastínicos aumentados de tamaño. Corazón de tamaño normal. No hay derrame pericárdico. Placas ateromatosas calcificadas aórticas.
Impresión: Ascenso diafragmático derecho con atelectasias subsegmentarias bilaterales mayores a derecha. Ateromatosis aórtica.